DESCRIPCIÓN DE HALLAZGOS:
Tubo endotraqueal en posición adecuada. Ambos catéteres yugulares con su extremo distal en aurícula derecha. Derrame pleural bilateral de moderada cuantía, con atelectasia pasiva en parénquima pulmonar adyacente. Estructuras vasculares mediastínicas de trayecto y calibre normales. Focos de condensación y atenuación en vidrio esmerilado en ambos lóbulos superiores. Corazón de tamaño normal. Pericardio fino. Resumen. Foco de condensación y atenuación en vidrio esmerilado posiblemente de origen inflamatorio.